Hallazgos:
Examen técnicamente adecuado, con buena opacificación de la arteria pulmonar y sus ramas. No se observa defectos de llenado sugerentes de trombos. Tronco de la arteria pulmonar mide 29 mm. Grandes vasos mediastínicos de trayecto y calibre normal. Cámaras cardíacas de tamaño conservado. Con relación VD/VI < a 1. Catéter venoso de inserción periférica derecho con extremo distal en vena cava superior. No se observa adenopatías mediastínicas. Superficies pleurales sin alteraciones. Vía aérea central permeable. Significativa progresión del compromiso pulmonar, con mayor extensión de los focos neumónicos abarcando aproximadamente un 80% del volumen pulmonar, de predominio peribroncovascular. Gran parte de las opacidades en vidrio esmerilado han sido reemplazadas por condensaciones que comprometen ampliamente los lóbulos inferiores y el aspecto posterior de los superiores. Han aparecido pequeñas lesiones quísticas en relación a las condensaciones, la mayor apical derecha de 10 mm. Disminución de la densidad hepática.

Impresión diagnóstica:
Sin evidencia de tromboembolismo pulmonar. Significativa progresión de la neumonía viral multifocal, con mayor extensión del compromiso y desarrollo de condensaciones. Por sus características imagenológicas impresiona secundaria más probablemente a P. Jiroveci (patrón indeterminado para COVID-19). Resto sin cambios significativos.